Hallazgos: Vía aérea principal permeable. No se observa focos de condensación ni nódulos pulmonares sospechosos. Tenues densidades en vidrio esmerilado periféricas en el lóbulo inferior derecho y segmentos basales posteriores de los lóbulos inferiores. No se observa derrame pleural. Aorta ascendente aumentada de calibre hasta 45 mm. Restantes vasos de calibre normal. No se observa calcificaciones parietales en la aorta. Corazón de tamaño conservado, con extensas calcificaciones en el plano valvular aórtico. Mínima cantidad de líquido pericárdico. Linfonodos mediastínicos de aspecto normal. Esqueleto torácico sin lesiones destructivas. Disminución difusa de la densidad hepática.
Impresión diagnóstica: Signos de enfermedad valvular aórtica. Dilatación de aorta ascendente. Tenues opacidades en vidrio esmerilado en lóbulos inferiores, inespecíficas, pudieran ser de origen inflamatorio. De estimarse necesario, se sugiere controlar. Esteatosis hepática difusa.